Descripción de hallazgos:
Árbol tráqueo-bronquial principal permeable. Aorta toraxica de trayecto y calibre normal. Arteria pulmonar aumentada de calibre mide 35 mm de diámetro. Pulmones bien insuflados, sin sombras de condensación ni nódulos. derrame pleural leve bilateral. Atelectasias de segmentos posteriores de ambos pulmones.. No se observa linfonodos mediastínicos aumentados de tamaño. Corazón izquierdo de tamaño normal. Aumento de tamaño cavidades derechas.

Impresión:
Signos de hipertension pulmonar asociado a aumento de tamaño de cavidades derechas